Hallazgos:
Vía aérea principal permeable, con escasas secreciones en el lumen de la tráquea y bronquios. Engrosamiento de las paredes bronquiales bilateral y algunas bronquiectasias cilíndricas bilaterales, especialmente en los lóbulos superiores. . Extenso enfisema pulmonar bilateral paraseptal y centrolobulillar, con presencia de grandes bulas bilaterales, la mayor en el lóbulo superior derecho de 78 mm. Fenómenos de retracción en lóbulos superiores. Opacidad focal nodular de 15 mm en el lóbulo medio, sin variaciones significativas de tamaño. Cambios de aspecto postquirúrgico pleuropulmonares derechos. Leve hidroneumotórax derecho. Algunos focos de engrosamiento pleural bilaterales con calcificaciones. Grandes vasos mediastínicos de calibre conservado, con algunas placas de ateroma parcialmente calcificadas parietales aórticas. Corazón de tamaño normal. Calcificaciones en arterias coronarias. Linfonodos paratraqueales inferiores derechos, subcarinales y paraaórticos derechos de hasta 13 mm. Enfisema de las partes blandas en la pared torácica anterolateral derecha y de las regiones supraclaviculares. Leve neumomediastino. Nódulo suprarrenal izquierdo de 18 mm. Pequeña hernia hiatal por deslizamiento.

Impresión diagnóstica:
Extenso enfisema buloso pulmonar bilateral. Leve hidroneumotórax derecho. Opacidad pulmonar focal derecha de naturaleza indeterminada, sin variaciones significativas de tamaño. Enfisema de partes blandas pared torácica, regiones supraclaviculares y leve neumomediastino. Linfonodos mediastínicos aumentados de tamaño. Ateromatosis cálcica aórtica y de arterias coronarias.